Tomografía computada de tórax
Hallazgos: Vía aérea central permeable. No se observan focos de condensación en el parénquima pulmonar. Tenue patron de atenuación en mosaico. No se observa nodulos pulmonares sospechosos mayores de 3 mm de diámetro. No se observa derrame pleural. Corazón aumentado de tamaño. Aorta de trayecto y calibre normal, con algunas placas ateromatosas cálcicas en arco y aorta descendente. Dilatación del tronco de la arteria pulmonar (35 mm) y ramas intrapulmonares. Leve derrame pericárdico. Algunos linfonodos paratraqueales en ventana aorto-pulmonar y subcarinales, menores de 10 mm. Anquilosis y acuñamiento de cuerpos vertebrales T10-T11. En corte de abdomen se observa colelitiasis y calcificaciones parietales vesiculares.
Impresión diagnóstica: Signos de hipertensión pulmonar, sin evidencia de enfermedad pulmonar difusa. Si se considera clínicamente pertinente podemos complementar estudio con contraste para descartar tromboembolismo pulmonar crónico. Cardiomegalia y leve derrame pericárdico. Ateromatosis aórtica. Colelitiasis y signos de vesícula en porcelana.